Tomografía computada de tórax

Hallazgos:
Árbol traqueo-bronquial principal permeable. Pulmones sin imágenes de condensación ni nódulos sospechosos. Superficies pleurales y pericardio sin alteraciones. Cámaras cardiacas de tamaño conservado, con relación VD/VI < 1. Defecto de llene para ramas arteriales del segmento basal anteromedial del LII, compatibles con trombo. Tronco de la arteria pulmonar mide 21 mm. Grandes vasos mediastínicos de trayecto y calibre normales. No se observan linfonodos mediastínicos aumentados de tamaño. Esqueleto torácico sin lesiones.

Impresión:
Signos de tromboembolismo pulmonar agudo para ramas segmentarias del LII, sin sobrecarga ventricular derecha. Informado telefónicamente a Enf. Valle Intermedio Quirúrgico.